TOMOGRAFÍA COMPUTADA DE TÓRAX
HALLAZGOS: Se obtuvo adecuada opacificación tanto de territorio aórtico como de arteria pulmonar torácicos. La aorta torácica es de calibre normal (4 cm. porción ascendente 2.7 cm. descendente), presenta lev calcificación ateromatosa del arco y segmento descendente sin placas ulceradas. Troncos supraaórticos permeables, tortuosos. Tronco de la arteria pulmonar aumentado de calibre (33 mm.), con adecuada permeabilidad de las ramas intrapulmonares valorando hasta nivel subsegmentario. No hay dilatación de las arterias bronquiales. Corazón levemente aumentado de tamaño en forma global, la relación de diámetro entre ventrículo derecho y ventrículo izquierdo es menor a 1. Calcificaciones en arterias coronarias y stent en coronaria descendente anterior. No hay alteraciones pericárdicas, ni derrame pleural. Tráquea y bronquios centrales permeables. Valoración del parénquima pulmonar limitada por artefacto de movimiento respiratorio, opacidades atelectásicas bibasales. Hallazgo incidente de un nódulo suprarrenal derecho de 22 mm. con densidad espontánea de menos 2 UH. Nódulo pulmonar calcificado en el lóbulo superior derecho de 10 mm. y linfonodo calcificado en el hilio pulmonar derecho sugerentes de enfermedad granulomatosa antigua.
IMPRESIÓN DIAGNÓSTICA: Adenoma suprarrenal derecho. No hay evidencia de síndrome aórtico agudo ni tromboembolismo pulmonar. Signos de hipertensión pulmonar. Ateromatosis aorto coronaria.